Tomografía computada de tórax

Antecedentes clínicos:
Adenocarcinoma de endometrio en control. Diabética insulinodependiente.

Hallazgos:
Tráquea y bronquios de calibre normal, permeables. No se identifican lesiones nodulares pulmonares ni áreas de condensación. Banda atelectásica subsegmentaria en lóbulo medio y en língula. No se identifica derrame pleural. Corazón de tamaño normal. Foramen oval permeable como hallazgo incidental. Arteria pulmonar de 25 mm. Aorta de calibre normal, con placa ateroma calcificadas paredes. Tronco vasculares supraaórticos calibres normales. No se identifican adenopatías en mediastino. Cambios degenerativo de la columna dorsal. No se identifican lesiones óseas destructivas.

Impresión diagnóstica:
Examen sin evidencias de diseminación al tórax. Ateromatosis aortocoronaria.